INFORME DE TC DE TÓRAX

HALLAZGOS:
Configuración esternal en pectus excavatum, que resulta de una disminución del diámetro anteroposterior del tórax, con un índice de Haller de aproximadamente 2,9. Arbol traqueobronquial principal permeable. En el parénquima pulmonar no se observa áreas de condensación, bronquiectasias ni otras alteraciones. El esternón así desplazado determina impronta por sobre la pared libre del ventrículo derecho la cual se observa incursada. Timo de tamaño normal para la edad. Aorta y arteria pulmonar de calibre y trayecto normal. No hay derrames pleural ni pericárdico.

IMPRESIÓN:
Pectus excavatum.